Informe de TC de tórax
Hallazgos: Tráquea y bronquios principales permeables. Leve engrosamiento e imágenes de impactación mucosa bronquial, algo mayor en lóbulo superior izquierdo e inferior derecho. Bandas parenquimatosas atelectásicas apicales izquierdas, que determinan leve disminución de volumen del lóbulo superior izquierdo, con compromiso algo mayor en segmento apicoposterior, donde se observan algunos granulomas calcificados y bronquiolitos, de aspecto secuelar. Pequeñas bronquiectasias quísticas en segmento medial del lóbulo inferior derecho, asociado a engrosamiento bronquial e imágenes de impactación mucosa. No se identifican focos de condensación ni nódulos pulmonares de aspecto sospechoso. Finas bandas atelectásicas en lóbulo medio y língula. Grandes vasos mediastínicos de calibre y trayecto conservados. Leve calcificación parietal aórtica y en arteria subclavia izquierda. Corazón de tamaño normal. No se identifican adenopatías mediastínicas ni hiliares. Esqueleto torácico sin lesiones destructivas ni infiltrativas evidentes. Pequeña hernia hiatal por deslizamiento. Pequeños cálculos calcificados en porción declive de la vesícula biliar.
Impresión: Cambios de aspecto inflamatorio de la vía aérea. Bronquiectasias en lóbulo inferior derecho. Secuelas de TBC en lóbulo superior izquierdo Leve ateromatosis aórtica. Pequeña hiatal. Colecistolitiasis.